Informe de TC de tórax

Hallazgos:
El árbol tráqueo bronquial principal se observa permeable con secreciones en el lúmen traqueal. No se observan linfonodos mediastínicos aumentados de tamaño. Aorta y arteria pulmonar de trayecto y calibre habitual, no se observan defectos de llene. Imágenes en vidrio esmerilado centroacinar y peri-broncovascular bibasales, de predominio derecho. Se observa un nódulo ovalado de bordes bien definidos, no calcificado, subpleural ubicado en el lóbulo superior derecho de 4 mm. No se observa derrame pleural.

Impresión:
Las imágenes en vidrio esmerilado previamente descritas sugieren sangrado pulmonar. Considerar dentro de los diagnósticos diferenciales una vasculitis. Nódulo subpleural derecho.